Informe de TC de tórax

Descripción de hallazgos:
Examen técnicamente adecuado, con buena opacificación de la arteria pulmonar y sus ramas. No se observan defectos de llene en el árbol arterial pulmonar compatibles con trombos. Tronco de la arteria pulmonar de 26 mm de diámetro. Cámaras cardiacas de tamaño conservado, con relación VD/VI < 1. Aorta de calibre conservado con placas ateromatosas calcificadas en su arco y segmento descendente. No se observan linfonodos mediastínicos aumentados de tamaño. Superficies pleurales y pericardio sin alteraciones. Árbol traqueo-bronquial principal permeable. Engrosamiento de la pared bronquial asociado a impactaciones mucosas y nódulos centrolobulillares con disposición en árbol en brote predominio en ambos lóbulos superiores y lóbulo medio. No se observan focos de condensación y nódulos sospechosos. Esqueleto torácico sin lesiones traumáticas ni infiltrativas evidentes. Nódulos hipodensos de hasta 8 mm en el riñón izquierdo compatible con quistes

Impresión:
Examen sin evidencias de tromboembolismo pulmonar. Engrosamiento de las paredes bronquiales asociado a impactaciones mucosas y nódulos centrolobulillares con disposición en árbol en brote, en contexto de bronquiolitis. Quistes renales izquierdos